Informe de TC de tórax
Hallazgos: Árbol tráqueo-bronquial principal permeable. Grandes vasos mediastínicos de trayecto y calibre normal. Pulmones bien insuflados, sin sombras de condensación ni nódulos. No se observa derrame pleural. No se observa linfonodos mediastínicos aumentados de tamaño. Corazón de tamaño normal. Defecto de llene parcial en el lumen de la vena yugular izquierda.
Impresión: Examen sin evidencia de extensión intratorácica de su enfermedad de base. Trombo en vena yugular izquierda.